Tomografía computada de tórax
Hallazgos: Vía aérea principal permeable. Tubo traqueal bien situado, con extremo distal a 20 mm de la carina. Moderado derrame pleural bilateral sin signos de organización, con densidad de agua, determina atelectasias parciales de los segmentos posteriores de los lóbulos inferiores y de los segmentos posterior del lóbulo superior derecho y apicoposterior del lóbulo izquierdo. No se observa neumotórax. Engrosamiento septal liso difuso, de predominio en lóbulos superiores con algunas opacidades en vidrio esmerilado perihiliares. Corazón con aumento de tamaño del ventrículo izquierdo. Grandes vasos mediastínicos de trayecto conservado. Aumento del diámetro del tronco de la arteria pulmonar, mide hasta 31 mm. Leve dilatación de arterias bronquiales desde aorta descendente proximal hasta 3 mm. No se observa adenopatías mediastínicas ni axilares.Los linfonodos retrocrurales persisten de similar tamaño y morfología. Catéter venoso epicutáneo derecho con extremo distal en vena cava superior, sin cambios y catéter venoso central yugular izquierdo con extremo distal en aurícula derecha. Sonda enteral avanzada a abdomen. Fracturas por insuficiencia de algunos cuerpos vertebrales dorsales sin colapso del cuerpo vertebral. Glándula tiroides disminuida de tamaño, heterogénea.
Impresión: Derrame pleural moderado bilateral. Algunos signos de edema pulmonar. Aumento de diámetro del tronco de la arteria pulmonar, hallazgo sugerente de hipertensión pulmonar. Resto sin hallazgos de relevancia que consignar.